TC de tórax

Hallazgos:
Examen parcialmente limitado por artefacto de movimiento respiratorio y adquisición en espiración. Árbol tráqueo-bronquial principal permeable. Leve engrosamiento de las paredes bronquiales bilateral, especialmente en lóbulos inferiores. Atelectasia parcial de las regiones posteriores de los lóbulos inferiores. Nódulo pulmonar de 4 mm en el lóbulo medio. No se observa derrame pleural. Engrosamiento pleural apical bilateral, algo mayor a derecha, inespecífico. No se observa linfonodos mediastínicos aumentados de tamaño. Grandes vasos mediastínicos de trayecto y calibre normales. Placas de ateroma mixtas en pared aórtica y troncos supraaórticos. Corazón de tamaño levemente aumentado, con crecimiento de la aurícula izquierda. Hipertrofia parietal del ventrículo izquierdo. Calcificaciones en arterias coronarias. Acuñamiento y aumento de densidad del cuerpo vertebral T10. Nódulo parcialmente calcificado en región mamaria derecha. Pequeña hernia hiatal por deslizamiento.

Impresión:
Pequeño nódulo pulmonar derecho de naturaleza indeterminada. Atelectasia parcial de los lóbulos inferiores. Ateromatosis aórtica, de troncos supraaórticos y de arterias coronarias. Cardiomegalia leve e hipertrofia del VI. Acuñamiento del cuerpo vertebral T10.